DESCRIPCIÓN DE HALLAZGOS: Persiste leve derrame pleural bilateral, algo mayor a izquierda. No han aparecido focos de condensación ni neumotórax. Estructuras vasculares del mediastino sin cambios. No se observa colecciones líquidas en las porciones visibles del cuello. Algunos linfonodos cervicales de hasta 13 mm. Resto sin cambios.